Tomografía computada de tórax
Hallazgos: Árbol traqueo-bronquial principal permeable. No se observa focos de condensación ni nódulos sospechosos. Leve engrosamiento septal liso en los ápices pulmonares. Mínimo neumotórax izquierdo. Derrame pleural bilateral leve a moderado, asociado a atelectasias parciales de los lóbulos inferiores, el derrame derecho presenta algunos contornos convexos. Catéter de drenaje pleural tipo pigtail, con extremo distal en el receso anterolateral izquierdo. Cardiomegalia, a expensas de las aurículas, mayor la derecha. Calcificaciones coronarias. Moderado derrame pericárdico. Dilatación de las venas suprahepáticas y de la vena cava inferior. Grandes vasos mediastínicos permeables. Ateromatosis aórtica y de vasos supraaórticos. Tronco de la arteria pulmonar de 24 mm de diámetro. No se observan linfonodos mediastínicos aumentados de tamaño. Esqueleto torácico sin lesiones de aspecto destructivo. Osteopenia difusa. Cambios degenerativos multisegmentarios y aumento de la cifosis de la columna dorsal. Fractura por aplastamiento y esclerosis del cuerpo vertebral de T5. Nódulo tiroideo izquierdo hipodenso de 14 mm.
Impresión diagnóstica: Derrame pleural bilateral, a derecha con signos de loculación. Neumotórax izquierdo laminar, en contexto de procedimiento reciente. Cardiomegalia a expensas de las aurículas y leve derrame pericárdico. Ateromatosis aortocoronaria y de vasos supraaórticos. Fractura por aplastamiento del cuerpo vertebral de T5. Nódulo tiroideo izquierdo